TC de tórax
Descripción de hallazgos: Vía aérea central permeable. Alteraciones en el polo pulmonar caracterizada por opacidad en vidrio esmerilado de predominio basal, trazas de enfisema, y una cicatriz retráctil del lóbulo superior izquierdo, de placa pleural parcialmente calcificada en hemitórax anterior izquierdo. Nódulo ovalado de 5 mm en lóbulo medio (imagen 166) con características de linfonodo. La densidad del parénquima pulmonar no es homogénea, con extensa zona oligohemia a nivel del lóbulo superior izquierdo, probablemente paracicatricial. No observo panalización. Moderada calcificación de la aorta torácica. Corazón de tamaño normal. No observo adenopatías hiliares ni mediastínicas. No observo derrame pleural ni pericárdico.
Impresión diagnóstica: Mínimo enfisema. Signos sugerentes de neumonía intersticial descamativa. Cicatriz parenquimatosa del lóbulo superior izquierdo, asociada a placa pleural calcificada sugiere secuela de TBC. Ateromatosis aórtica.